Tomografía computada de tórax

Hallazgos:
Aorta torácica permeable y de calibre conservado en todos sus segmentos, no se observa flap de disección ni hematoma parietal. Presenta algunas placas de ateroma calcificadas en el arco y otras no calcificadas en la porción descendente, estas últimas de superficie irregular. Troncos supraaórticos permeables y de calibre normal. Tronco arterial pulmonar de calibre normal, sin trombos en sus ramas principales. Corazón de tamaño normal, no se observa derrame pericárdico. Calcificaciones en arterias coronarias. No se identificó derrame pleural ni adenopatías. Hernias diafragmáticas posteriores con contenido adiposo. Vía aérea principal permeable. Secreciones traqueales. No se observa condensaciones ni nódulos de carácter sospechoso. Nódulo sólido ovalado de 12 mm en relación a cisura accesoria en el lóbulo superior izquierdo, posiblemente linfonodo intrapulmonar. Leve enfisema pulmonar paraseptal y trazas de enfisema centrolobulillar. No se observa lesiones óseas de carácter agresivo.

Impresión diagnóstica:
Ateromatosis aórtica y coronaria. Enfisema pulmonar.